Hallazgos: Árbol traqueo-bronquial principal permeable. Engrosamiento difuso de las paredes bronquiales, con algunas calcificaciones. No se observa imágenes de condensación. Engrosamiento pleuropulmonar apical bilateral mayor a izquierda parcialmente calcificado, de aspecto cicatricial, sin cambios. El nódulo parcialmente calcificado en el segmento ápico posterior del LSI (imagen 7), no muestra cambios. Los nódulos pulmonares descritos en estudio anterior, en el segmento anterior del lóbulo superior derecho (imagen 176) y en el segmento lateral del lóbulo medio (imagen 240), no presentan cambios. Pequeños nódulos pulmonares bilaterales calcificados, benignos y uno paracisural derecho, con el aspecto de linfonodo intrapulmonar. Persisten las finas opacidades reticulares periféricas bibasales, sin cambios significativos. Leve enfisema paraseptal en lóbulos superiores, sin cambios significativos. No se identifica derrame pleural. Pericardio sin alteraciones. Corazón de tamaño normal. Ateromatosis de arterias coronarias. Grandes vasos mediastínicos de trayecto y calibre normales. Pequeña calcificación mediastínica anterior, inespecífica. No se observa linfonodos mediastínicos aumentados de tamaño, algunos están calcificados. Esqueleto torácico sin lesiones de aspecto agresivo.
Impresión: Examen sin cambios significativos.